Hallazgos: Árbol traqueo-bronquial principal permeable. Bandas atelectásicas bibasales posteriores y en la língula. No se observan focos de condensación ni nódulos. Derrame pleural laminar bilateral. Corazón de tamaño normal. Leve derrame pericárdico. Grandes vasos mediastínicos de trayecto y calibre normales. Placas de ateroma calcificadas en el arco aórtico. Medio mediastínicos aumentados de tamaño, de hasta 12 mm. Esqueleto torácico sin lesiones infiltrativas. Catéter venoso derecho con extremo distal en vena cava superior. Incidentalmente se observa vesícula biliar con calcificaciones parietales.
Impresión: Derrame pleural laminar bilateral. Leve derrame pericárdico. Linfonodos mediastínicos levemente aumentados de tamaño. Ateromatosis aortica.